TC de tórax
Descripción de hallazgos: En el territorio vascular pulmonar no se observan defectos de llene que sugieran tromboembolismo. El tronco de la arteria pulmonar es de calibre normal. No hay signos de sobrecarga ventricular derecha. Condensación en el lóbulo superior izquierdo con broncograma aéreo. No se observan signos de cavitación o necrosis. Leve condensación subpleural basal bilateral. No se observa derrame pleural. Aorta de calibre y configuración normal. Corazón de tamaño conservado. No se observan linfonodos hiliares o mediastínicos aumentados de tamaño.
Impresión: Condensación en el lóbulo superior izquierdo. No se observan signos de tromboembolismo pulmonar.